TOMOGRAFÍA COMPUTADA DE TÓRAX

HALLAZGOS:
Tráquea y bronquios principales permeables. Parénquima pulmonar sin focos de condensación. Elementos de fibrosis intra y interlobulillares de predominio periférico, asociado a bronquiolectasias por tracción, con gradiente ápico-basal, de similar magnitud en relación a estudio previo. Nódulo pulmonar calcificado de 6 mm (imagen 253) en segmento basal posterior del lóbulo inferior derecho, benigno. Nódulo de 3 mm parcialmente calcificado (imagen 129) en el segmento superior de la língula, sin cambios. No se observa nódulos sospechosos. Pleura y pericardio sin alteraciones. Corazón de tamaño normal. Grandes vasos mediastínicos de calibre y trayecto normales. Linfonodos mediastínicos de tamaño normal. Adenopatías hiliares bilaterales de hasta 10 mm a derecha, sin cambios respecto a examen previo. No se identifica lesiones óseas destructivas. Hernia diafragmática posterior derecha con contenido adiposo. Pequeño nódulo hipodenso tiroideo izquierdo.

IMPRESIÓN DIAGNÓSTICA:
Enfermedad pulmonar intersticial difusa con fibrosis, con patrón de posible UIP, sin cambios significativos. Adenopatías hiliares sin cambios.